TC de tórax

Hallazgos:
Vía aérea central permeable. No se observan focos de condensación ni nódulos mayores de 6 mm. Pequeños nódulos sólidos calcificados menores de 3 mm (imágenes 222, 244 y 249), benignos. Cardiomegalia con signos de crecimiento del VI. Tenues calcificaciones en plano valvular aórtico. Dilatación aneurismática de la aorta inmediatamente posterior al istmo de hasta 42 mm, recuperando calibre normal a distal. Resto de los grandes vasos mediastínicos de trayecto y calibre normales. No se observan adenopatías mediastínicas ni axilares. No se identifican lesiones óseas destructivas. Pequeña lesión exofítica renal derecha de 10 mm indeterminada, no caracterizable en este estudio no contrastado. Signos de daño hepático crónico. Pequeñas adenopatías en ligamento gastrohepático hasta 7 mm.

Impresión:
Estudio sin signos de enfermedad pulmonar asociada a exposición de sílice. Cardiomegalia, con crecimiento ventricular izquierdo. Dilatación aneurismática aórtica post-ístmica. Signos de daño hepático crónico asociado a pequeñas adenopatías gastro-hepáticas.